TC de tórax
Hallazgos: Vía aérea principal permeable. No se observa imágenes de condensación. Pequeños nódulos de 2 mm en segmento medial del lóbulo medio (imagen 123) y anterior del lóbulo superior izquierdo (imagen 78) . No se observa derrame pleural ni neumotórax. Grandes vasos mediastínicos de calibre y trayecto normales. Corazón de tamaño normal. No se observa linfonodos mediastínicos mayores de 10 mm.
Impresión: Pequeños nódulos pulmonares bilaterales de naturaleza indeterminada.